TC de tórax
Hallazgos: Cánula de traqueostomía bien posicionada. Tráquea distal a la cánula y bronquios principales permeables. Disminución significativa del derrame pleural bilateral, siendo actualmente mínimo a derecha y leve a izquierda. Drenaje tipo pigtail en cavidad pleural derecha. También ha disminuido el componente atelectásico de ambos lóbulos inferiores, observando en este control bandas subsegmentarias bibasales y algunas áreas de vidrio esmerilado, mayor a izquierda. Persisten las opacidades en vidrio esmerilado así como los nódulos centrolobulillares bilaterales que han disminuido discretamente en lóbulos superiores. En este control se han hecho más evidentes las opacidades nodulares centrolobulillares en lóbulo medio, algunas de configuración tipo árbol en brote, así como un pequeño foco de condensación en la língula. Disminución del engrosamiento septal liso bilateral, de aspecto congestivo. Corazón aumentado de tamaño, con crecimiento de aurícula izquierda. Pericardio fino, sin derrame. Dilatación de la arteria pulmonar, mide 35 mm, de mayor calibre. Linfonodos mediastínicos y cervicales bajos sin cambios. Sonda lateral avanzada al estómago. Vía venosa yugular derecha con extremo distal en aurícula derecha. Resto del estudio sin variaciones significativas.
Impresión diagnóstica: Múltiples nódulos centrolobulillares y opacidades en vidrio esmerilado bilaterales que han disminuido levemente respecto estudio previo e impresionan de origen inflamatorio infeccioso. Menores signos de congestión pulmonar. Cardiomegalia e hipertensión pulmonar. Derrame pleural bilateral, que ha disminuido significativamente. Resto sin variaciones significativas.